TC de tórax

Hallazgos:
Aorta y arteria pulmonar de calibre normal, calcificaciones del arco aórtico, aorta descendente y arterias coronarias, de carácter moderado. No observo adenopatías mediastínicas. Vía venosa subclavia izquierda con extremo distal en tronco venoso izquierdo. No observo derrame pericárdico. Condensación atelectásica de ambos lóbulos inferiores, asociada a derrame laminar. Ocupación parcial de bronquio segmentarios de ambos lóbulos inferiores por material hipodenso sugerente de secreciones. Tubo traqueal bien posicionado. Sonda enteral por esófago torácico en extremo distal dirigido al abdomen. Tiroides aumentada de tamaño de densidad heterogénea. Pulmones poco insuflados, con atelectasia parcial de ambos lóbulos inferiores. No observo masas pulmonares.

Impresión:
Atelectasia parcial de ambos lóbulos inferiores. Ocupación parcial de bronquios distales de ambos lóbulos inferiores de aspecto hiper secretor. Ateromatosis aorto coronaria. Bocio.